TOMOGRAFÍA COMPUTADA DE TÓRAX

DESCRIPCIÓN DE HALLAZGOS:
Traqueostomía permeable, traquea y bronquios principales de calibre conservado, sin lesiones. No hay adenopatías mediastínicas, hiliares, ni supraclaviculares y los grandes vasos del mediastino son de calibre y trayecto normal. Corazón de tamaño normal. Pequeña calcificación en el velo anterior de la válvula mitral. No hay derrame pleural ni pericárdico. Pulmones de volumen y arquitectura normal, no se demostró nódulos o masas sospechosas.

IMPRESIÓN DIAGNÓSTICA:
Mínimo enfisema pulmonar, restos sin hallazgos de significado patológico.